Hallazgos:
Vía aérea principal permeable. Atelectasia parcial de los lóbulos inferiores. Moderado derrame pleural bilateral, mayor a izquierda. Focos de engrosamiento pleural en la región apical del lóbulo superior derecho y en el segmento anterior del lóbulo superior izquierdo a la altura del tercer arco costal anterior con aumento de partes blandas en la pared y perdida de definición cortical ósea.. Grandes vasos mediastínicos permeables, de calibre conservado. Corazón de tamaño normal. Linfonodos cervicales inferiores, mediastínicos prevasculares, paratraqueales superiores e inferiores bilaterales, subaórticos, y retrocrurales derechos aumentados de tamaño hasta 20 mm en la región cervical izquierda. No se observan adenopatías axilares. Lesiones escleróticas de aspecto permeativo de la columna dorsal, mas destacado en cuerpos vertebrales inferiores y también se observan algunas lesiones costales. Pequeña fractura del tercer arco costal anterior izquierdo.

Impresión:
Adenopatías cervicales inferiores y mediastínicas, concordantes con diagnóstico de referencia. Derrame pleural bilateral moderado. Compromiso óseo de aspecto secundario.